INFORME DE TC DE TÓRAX
DESCRIPCIÓN DE HALLAZGOS: Árbol tráqueo-bronquial principal permeable, con disminución de calibre del bronquio para el segmento apicoposterior del LSI, por compresión extrínseca de adenopatía hiliar ipsilateral. Grandes vasos mediastínicos de trayecto y calibre normales. Pulmones bien insuflados, sin imágenes de condensación. Se identifican al menos 5 nódulos pulmonares sólidos bilaterales, menores de 4mm. (Imágenes 35, 83 ,95,128,132) No se observa derrame pleural. Hernias diafragmáticas bilaterales, de contenido adiposo. Adenopatías hiliares, mediastínicas (paraaórtica, aortopulmonares, de cadenas mamarias), retrocrulares y subpectorales de hasta 26mm. Corazón de tamaño normal. Esqueleto torácico sin lesiones de aspecto agresivo.
IMPRESIÓN DIAGNÓSTICA: Nódulos pulmonares sólidos bilaterales, asociados a adenopatías mediastínicas sugerente de compromiso secundario de su primario conocido.